TC de tórax
Antecedentes Clínicos: Obs. Mediastinitis Árbol tráqueo-bronquial principal permeable. Grandes vasos mediastínicos de trayecto y calibre normal. Alambres de sutura esternal sin alteraciones. No observo dehiscencia esternal. Sin neumomediastino. Derrame pericardico leve . Liquido retroesternal de predominio superior, con un espesor de hasta 1cm., sin gas asociado. Atelectasias pasivas segmentarias de ambos lóbulos inferiores. No se observan nódulos pulmonares. Derrame pleural bilateral leve. No se observa linfonodos mediastínicos aumentados de tamaño. Corazón de tamaño normal. Clips de cirugía de ravascularizacion. Cambios degenarativos de la columna dorsal I.R: Leves derrames pericardico y pleural Liquido retroesternal, en el conterto de cirugía reciente. Atelectasias pasivas segmentarias basales bilaterales.